Tomografía computada de tórax

Descripción de hallazgos:
Árbol traqueo-bronquial principal permeable. Bandas parenquimatosas subpleurales de predominio en los lóbulos inferiores, que se acompañan de tenues opacidades en vidrio esmerilado de predominio periférico. Bronquiectasias por tracción en los lóbulos inferiores. No se identifican nódulos sospechosos mayores a 5 mm. Superficies pleurales y pericardio sin alteraciones. Corazón aumentado de tamaño, con septo interventricular de hasta 19 mm de espesor. Ateromatosis coronaria. Calcificación de la válvula aórtica y mitral. Grandes vasos mediastínicos de trayecto y calibre normales. Tenues calcificaciones parietales del arco aórtico y de vasos supraaórticos. No se observan linfonodos mediastínicos mayores a 10 mm. Espondilosis dorsal. Esqueleto torácico sin lesiones traumáticas ni de aspecto agresivo.

Impresión:
Hallazgos que puede estar en el contexto de neumonía por COVID en resolución. Ateromatosis aorto-coronaria y de vasos supraaórticos. Esclerosis de la válvula aórtica y mitral. Cardiomegalia con hipertrofia ventricular izquierda. Espondilosis dorsal.